TC DE TÓRAX
DESCRIPCIÓN DE HALLAZGOS: Árbol tráqueo-bronquial principal permeable. Grandes vasos mediastínicos de trayecto y calibre normal. Pulmones bien insuflados, sin imágenes de condensación ni nódulos. No se observa derrame pleural ni neumotórax. No se observa linfonodos mediastínicos aumentados de tamaño. Corazón de tamaño normal.
IMPRESIÓN: Examen sin hallazgos patológicos.